Informe de TC de tórax
Descripción de hallazgos: CA de colon en quimioterapia. Hallazgos. Los nódulos pulmonares en control no presentan cambios. No han aparecido otros nódulos pulmonares. Tráquea y bronquios principales permeable. Estructuras vasculares mediastínicas de trayecto y calibre normales. Linfonodos hiliares, mediastínicos y axilares sin cambios . Corazón de tamaño normal. Pericardio fino. Catéter de quimioterapia con su extremo distal en aurícula derecha.
Impresión: CA de colon en control. Nódulos pulmonares estables en tamaño.